Informe de TC de tórax

Hallazgos:
Vía aérea principal permeable. No se observa imágenes de condensación. Atelectasias subsegmentarias del lóbulo inferior izquierdo. Enfisema pulmonar centrolobulillar y paraseptal bilateral. Nódulo sólido parcialmente delimitado, de bordes espiculados, con broncograma aéreo en el segmento apical del lóbulo superior derecho, que mide aproximadamente 22 x 24 mm. Algunos nódulos pulmonares bilaterales calcificados, de aspecto granulomatoso. Nódulos pulmonares de 2 mm en el segmento apical del lóbulo superior derecho y apicoposterior del lóbulo superior izquierdo. Aumento de calibre de la aorta ascendente de hasta 41 mm. Dilatación focal de la aorta descendente torácica, a la altura de la aurícula izquierda, de 42 mm. Extensas calcificaciones parietales aórticas y de troncos supraaórticos. Aumento de calibre del tronco de la arteria pulmonar hasta 34 mm. Corazón globalmente aumentado de tamaño, con calcificaciones extensas en arterias coronarias. Linfonodos mediastinicos paratraqueales bilaterales, prevasculares y subcarinales hasta 10 mm. Lesiones focales renales bilaterales, algunas de ellas de aspecto quístico a derecha y otras espontáneamente hiperdensas a izquierda, la mayor de 20 mm. Aplastamiento del cuerpo vertebral L1. Suturas metálicas de esternotomía con discontinuidad de la sexta asa de alambre. Clips quirúrgicos de cirugía de revascularización miocárdica.

Impresión:
Regresión del derrame pleural y condensación basal derecha. Nódulo pulmonar del lóbulo superior derecho persistente sospechoso de una lesión neoplásica. Enfisema pulmonar. Pequeños nódulos pulmonares bilaterales de naturaleza indeterminada, más probablemente benignos. Resto del examen sin variaciones.